TC de tórax
Hallazgos: Examen técnicamente adecuado con suficiente cantidad de contraste en el tronco del principal. No se observan defectos de llene en el tronco de la arteria pulmonar ni en sus principales ramas. Grandes vasos mediastínicos de calibre y trayecto conservado. El tronco de la arteria pulmonar mide 21 mm. Corazón de tamaño normal. Relación VD / VI menor a 1. Superficies pleurales y pericárdicas sin alteraciones. No se observan linfonodos mediastínicos mayores de 10 mm de diámetro menor. Árbol traqueo bronquial principal permeable. Pulmones bien insuflados. No se observa foco de condensación ni nódulos mayores de 4 mm de diámetro. Porciones visibles del esqueleto torácico sin lesiones traumáticas ni destructivas. Disminución difusa de la densidad hepática.
Impresión diagnóstica: Examen sin evidencia de tromboembolismo pulmonar. Esteatosis hepática.